DESCRIPCIÓN DE HALLAZGOS: Vía aérea principal permeable, con engrosamiento difuso de las paredes bronquiales. Enfisema pulmonar de predominio paraseptal bilateral, con algunas bulas apicales de hasta 3,4 cm, especialmente a derecha. No se observa focos de condensación. Opacidad nodular alargada de 4 mm en el segmento lateral del lóbulo medio, que impresiona corresponder a impactación mucosa. No se observa nódulos pulmonares mayores de 4 mm. Grandes vasos mediastínicos permeables. La aorta ascendente mide 40 mm. Placas de ateroma parcialmente calcificadas parietales aórticas y en troncos supraaórticos. Corazón de tamaño normal. Linfonodos mediastínicos de tamaño normal. Reservorio de quimioterapia subcutáneo pectoral izquierdo con catéter con extremo distal en vena cava superior. Lesiones escleróticas de distribución difusa en cuerpos vertebrales dorsales y aplastamiento de cuerpo vertebral T2, sin cambios significativos.
IMPRESIÓN DIAGNÓSTICA: Lesiones osteoblásticas en columna dorsal de aspecto secundario. Enfisema pulmonar. Dilatación de aorta ascendente. Ateromatosis aórtica y de troncos supraaórticos.